Tomografía computada de tórax

Descripción de hallazgos:
Adecuado contraste de la arteria pulmonar y sus ramas principales. No se observa defectos de llene sugerentes de trombo. El tronco de la arteria pulmonar es de calibre normal, mide 24 mm. Corazón aumentado de tamaño, con una relación ventrículo derecho/ventrículo izquierdo mayor a 1. Grandes vasos mediastínicos de trayecto y calibre normales. Múltiples placas de ateroma calcificadas en la aorta, troncos supraaórticos y arterias coronarias. Tráquea y bronquios principales permeables. No se observa focos de consolidación. Bandas atelectásicas en lóbulos inferiores. Leve derrame pleural bilateral. Edema de tejido adiposo mediastinico , subcutaneo y periportal. No se observa linfonodos mediastínicos aumentados de tamaño. Suturas metálicas de esternotomía. Válvula aórtica protésica. Catéter venoso subclavio derecho con extremo distal en vena cava superior. Nódulo hipodenso de 6 mm en el lóbulo tiroídeo derecho.

Impresión:
Examen negativo para tromboembolismo pulmonar. Bandas atelectásicas bibasales. Leve derrame pleural bilateral. Ateromatosis cálcica de aorta, troncos supraaórticos y de arterias coronarias. Nódulo tiroídeo derecho.